Antecedente: Vasculitis de Wegener con compromiso ocular y glótico.

Impresión:
Tráquea y bronquios permeables. Parénquima sin focos de condensación o nódulos. No se observa derrame pleural. Aorta y arteria pulmonar de calibre conservado. Corazón de tamaño normal. Linfonodos hiliares y mediastínicos sin alteraciones. Esófago de grosor conservado. Estructura ósea sin lesiones. En la región visible de la glotis no se observan alteraciones. Impresión: Examen sin hallazgos significativos.